Informe de TC de tórax

Descripción de hallazgos:
Examen técnicamente adecuado, con buena opacificación de la arteria pulmonar y sus ramas. No se observan defectos de llene en el árbol arterial pulmonar compatibles con trombos. Tronco de la arteria pulmonar de 26 mm de diámetro. Cámaras cardiacas de tamaño conservado, con relación VD/VI < 1. Grandes vasos mediastínicos sin alteraciones. No se observan linfonodos mediastínicos aumentados de tamaño. Superficies pleurales y pericardio sin alteraciones. Árbol traqueo-bronquial principal permeable. No se identifica imágenes de condensación ni nódulos sospechosos. Esqueleto torácico sin lesiones. Ascenso completo del estómago hacia el tórax. Los segmentos visibles del abdomen se reconoce dilatación de la pelvis renal. Incidentalmente se observa dilatación calicial del riñòn derecho, sugiriendo hidronefrosis.

Impresión:
Examen sin evidencias de tromboembolismo pulmonar. Herniación gástrica completa con estómago intratorácico.